Informe de TC de tórax

Antecedentes:
Tuberculosis tratada, tabaquismo activo. No se cuenta con estudios previos.

Hallazgos:
Árbol traqueo-bronquial principal permeable. Leve enfisema pulmonar centrolobulillar y paraseptal. Alguna bandas atelectásicas subsegmentarias bibasales. Nódulo parcialmente calcificado en el ápice derecho, mide 9 mm (imagen 47). Nódulo cisural derecho, de 6 mm con aspecto de linfonodo intrapulmonar (imagen 151). No se identifica foco de condensación ni nódulos sospechosos. Opacidades reticulares y en vidrio esmerilado periféricas bilaterales, de predominio en los lóbulos inferiores, con aisladas bronquiectasias por tracción, sin panalización. Cambios fibróticos periosteofíticos en el lóbulo inferior derecho. No se observa derrame pleural ni pericárdico. Corazón de tamaño normal. Grandes vasos mediastínicos de trayecto y calibre normales. Ateromatosis aórtica. No se identifica adenopatías mediastínicas ni hiliares. No se identifican lesiones traumáticas ni destructivas en el esqueleto torácico. Hernia diafragmática posterior izquierda, de contenido adiposo. Leve dilatación de la vía biliar extrahepática hasta 10 mm.

Impresión diagnóstica:
Leve enfisema pulmonar. Signos de enfermedad pulmonar difusa, sin caracteres de especificidad. Ateromatosis aórtica. Dilatación de vía biliar.